TOMOGRAFÍA COMPUTADA DE TÓRAX

HALLAZGOS:
Árbol traqueo-bronquial principal permeable. Engrosamiento y leve dilatación bronquial irregular en el segmento posterior del lóbulo superior derecho. Leve disminución de volumen en el lóbulo inferior izquierdo y bronquiectasias cilíndricas aisladas hacía el segmento basal posterior. Atelectasias lineales en ambas bases pulmonares. No se observan imágenes de condensación. Nódulo sólido de 8 mm en segmento basal bilateral izquierdo. Superficies pleurales y pericardio sin alteraciones. Corazón de tamaño normal. Calcificaciones coronarias. Grandes vasos mediastínicos de trayecto y calibre normales. Ateromatosis aórtica y de vasos supraaórticos. No se observan linfonodos mediastínicos aumentados de tamaño. Esqueleto torácico sin lesiones traumáticas ni infiltrativas evidentes. Clips quirúrgicos en lecho vesicular.

IMPRESIÓN:
Sin hallazgos sugerentes de enfermedad pulmonar intersticial. Bronquiectasias aisladas en el lóbulo superior derecho con algunos cambios inflamatorios. Bandas atelectásicas basales. Pequeño nódulo pulmonar izquierdo inespecífico. Aterosclerosis aórtica y coronaria.